INFORME DE TC DE TÓRAX

HALLAZGOS:
Tráquea y bronquios: Normales. Parénquima. Nódulos y masas pulmonares bilaterales sin cambios de morfología o tamaño, el mayor de ellos de 39 mm ubicado en el lóbulo inferior derecho. No han aparecido otros nódulos. Dos nódulos en el lóbulo inferior izquierdo excavados actualmente con densidad de partes blandas y áreas centrales de menor densidad. Pleura: Normal. Aorta torácica y arteria pulmonar de calibre normal. Vía venosa en vena cava superior. Corazón de tamaño normal. Linfonodos mediastínicos e hiliares normales. Estructura ósea sin lesiones. Pared torácica: Sin hallazgos.

IMPRESIÓN:
Nódulos y masas pulmonares sin variaciones significativas.